Hallazgos: Examen técnicamente adecuado, con buena opacificación de la arteria pulmonar y sus ramas. No se observan defectos de llene en el árbol arterial pulmonar compatibles con trombos. Tronco de la arteria pulmonar de 27 mm de diámetro. Cámaras cardíacas de tamaño conservado, con relación VD/VI < 1. Grandes vasos mediastínicos sin alteraciones. No se observan linfonodos mediastínicos aumentados de tamaño. Superficies pleurales y pericardio sin alteraciones. Árbol traqueo-bronquial principal permeable. Opacidades bilaterales en vidrio esmerilado de distribución predominantemente periférica y peribroncovascular, que comprometen todos los lóbulos pulmonares, más acentuados en las bases. No se observan nódulos sospechosos mayores a 5 mm. Espondilosis dorsolumbar. Esqueleto torácico sin lesiones traumáticas ni de aspecto agresivo.
Impresión: Examen sin evidencia de tromboembolismo pulmonar. Hallazgos altamente sugerentes de neumonía por COVID-19.